TC de tórax
Hallazgos: Árbol traqueo-bronquial principal permeable. Se identifican dos traqueoceles en el tercio medio de la traquea. Parénquima pulmonar con patrón reticular de distribución periférico y predominio basal, asociado a bronquiectasias por tracción en el lóbulo medio, língula y ambos lóbulos inferiores. No observo condensación ni nodulos pulmonares. Opacidades en banda de aspecto retractil en el ápice derecho. Superficies pleurales lisas, sin derrame. Grandes vasos mediastínicos sin alteraciones. Calcificaciones parietales del arco y aorta descendente y de arterias coronarias. Linfonodos subaórticos y paraaórticos de hasta 11mm. Se observan algunas adenopatias subcarinales e hiliares izquierdas calcificadas. Corazón de tamaño normal Ascenso diafragmático izquierdo. Discopatía degenerativa de vértebras dorsales.
Impresión diagnóstica: Patrón reticular de predominio basal y periférico, asociado a bronquiectasias por tracción, probable patrón UIP. (Sin elementos de inconsistencia) Ateroesclerosis aortica y coronaria. Ascenso diafragmático izquierdo. Opacidades secuelares apicales derechas.